Hallazgos: Tráquea y bronquios principales permeables. Nódulo sólido con halo en vidrio esmerilado, de 9 mm entre los segmentos anterior y apicoposterior del lóbulo superior izquierdo. Se observan otras tres opacidades en vidrio esmerilado subpleurales, una de ellas en el segmento posterior del lóbulo superiores derecho y las restantes entre los segmentos basales posterior y lateral del lóbulo inferior derecho de 4-5 mm. Dos nódulos sólidos en los segmentos apicoposterior del lóbulo superior izquierdo (imagen 56) y en el segmento basal lateral del lóbulo inferior izquierdo (Imagen 175), de 3 mm y 4 mm, respectivamente. Quiste pulmonar aislado de 9 mm de la língula. Atelectasias subsegmentarias difusas. Superficies pleurales sin alteraciones. Corazón de tamaño normal. Tenues calcificaciones coronarias. Pericardio fino. Grandes vasos mediastínicos de trayecto y calibre normal. Leve ateromatosis aórtica. Adenopatía paratraqueal superior derecha de 12 mm Esqueleto tóracico sin lesiones traumáticas ni destructivas. Cambios degenerativos de la columna toracolumbar. Calcificación del ligamento longitudinal anterior en columna dorsal puede estar en contexto de DISH. Tiroides aumentada de tamaño, leve todo nodular de mayor en lóbulo derecho.
Impresión: Nódulo pulmonar con halo en vidrio esmerilado y focos de vidrio esmerilado puede corresponder a focos inflamatorio/infecciosos como primera posibilidad, si bien no se puede descartar origen neoplásico, se sugiere controlar. Nódulos pulmonares menores de 5 mm, de carácter indeterminado. Adenopatía paratraqueal derecha aislada, inespecífica. Mínima ateromatosis aortocoronaria. Bocio nodular.